INFORME DE TC DE TÓRAX
HALLAZGOS: Vía aérea central permeable. Pulmones adecuadamente insuflados, sin focos de condensación. Nódulos sólidos de 4 mm en la periferia del segmento lateral del lóbulo medio, subpleural en segmento basal lateral del lóbulo inferior derecho y en la periferia del segmento superior del lóbulo inferior izquierdo (imágenes 161, 209 y 158 respectivamente). Otro nódulo sólido de 3 mm en segmento basal lateral izquierdo (imagen 165). Otros pequeños nódulos calcificados menores a 2 mm en lóbulo medio e inferior derecho, benignos. No se identifica derrame pleural ni neumotórax. Corazón de tamaño normal, sin derrame pericárdico. Grandes vasos mediastínicos permeables, de trayecto calibre normales. No se identifican adenopatías mediastínicas ni axilares. Esqueleto óseo torácico sin lesiones de aspecto agresivo. Fractura antigua del séptimo arco costal posterior derecho. Cambios degenerativos de la columna dorsal.
IMPRESIÓN DIAGNÓSTICA: Estudio torácico sin evidencia de neoplasia primaria. Nódulos sólidos bilaterales, inespecíficos.